Tomografía computada de tórax
Hallazgos: Tráquea y bronquios principales derecho e izquierdo permeables. Algunas secreciones traqueales y ocupación del bronquio para el lóbulo inferior derecho asociado a atelectasia, sin cambios. Han aparecido extensos focos de condensación en el pulmón derecho asociado a opacidades en vidrio esmerilado circundantes. También se observa extenso vidrio esmerilado de distribución peribroncovascular en el pulmón izquierdo. Bandas atelectásicas basales izquierdas, sin variaciones. Persiste el derrame pleural bilateral, de leve mayor cuantía, asociado a engrosamiento pleural a derecha. Algunas burbujas aéreas en el espesor del derrame. Se ha retirado el tubo pleural derecho. Placas de ateroma aórticas hipodensas parcialmente calcificadas, sin cambios. Corazón de tamaño normal. Dilatación del tronco de la arteria pulmonar de hasta 32 mm. Resto de los grandes vasos mediastínicos de calibre y trayecto habituales. Persisten sin variaciones, las adenopatías mediastínicas, periesofágicas, axilares y cervicales inferiores. Hernia hiatal por deslizamiento. El hematoma pectoral izquierdo descrito, de discreto menor tamaño, actualmente mide 75 x 60 x 95 mm, con un volumen aproximado de 220 ml. Resto del estudio sin cambios relevantes.
Impresión diagnóstica: Extensos focos de condensación en el pulmón derecho, asociado a numerosas opacidades en vidrio esmerilado bilaterales de aspecto inflamatorio-infeccioso. Atelectasias de lóbulos inferiores. Leve derrame pleural bilateral de leve mayor magnitud, a derecha de aspecto exudativo. Hematoma pectoral izquierdo, de similar volumen.